INFORME DE TC DE TÓRAX
HALLAZGOS: Vía aérea principal permeable. No se observa imágenes de condensación. No se observa derrame pleural ni neumotórax. Grandes vasos mediastínicos de trayecto y calibre normales. Corazón de tamaño normal. En la actualidad, los linfonodos cervicales izquierdos y el linfonodo mamario izquierdo descritos previamente han disminuido significativamente de tamaño, ambos bajo los 5 mm. Expansores en ambas regiones mamarias.. Reservorio de quimioterapia en pared torácica anterior derecha con catéter con extremo en vena cava superior.
IMPRESIÓN DIAGNÓSTICA: Examen sin evidencias de diseminación secundaria intratorácica.